HALLAZGOS:
Tráquea y bronquios principales permeables. Pulmones adecuadamente insuflados, sin imágenes de condensación ni nódulos sospechosos. Superficies pleurales, pericardio sin alteraciones. Corazón y grandes vasos mediastino de calibre y trayecto normal, no se demostró adenopatías mediastínicas. No hay alteración de la pleura, ni el pericardio, no observo lesiones óseas destructivas. No se demostró lesiones óseas destructivas en el esqueleto torácico.

IMPRESIÓN DIAGNÓSTICA:
Sin evidencia de diseminación torácica.